Informe de TC de tórax

Hallazgos:
Vía aérea central permeable. No se observa focos de condensación ni nódulos sospechosos. No se observa derrame pleural ni pericárdico. Corazón de tamaño normal. Grandes vasos mediastínicos de trayecto calibre normales. No se observa adenopatías mediastínicas, hiliares ni axilares. No se observan lesiones óseas infiltrativas. Espondilosis dorsal baja.

Impresión:
Sin evidencia de diseminación torácica.